TOMOGRAFÍA COMPUTADA DE TÓRAX
HALLAZGOS: Árbol traqueobronquial principal permeable. Signos enfermedad intersticial caracterizado por retículo y vidrio esmerilado de distribución cortical bilateral y simétrica, asociado a aumento atenuación en vidrio esmerilado en esta misma zonas. Bronquiectasias por tracción bilaterales, sin evidencia de panalización. Las alteraciones no tienen predominio inferior categórico. No se observan signos sugerentes de cambios inflamatorios. En los cortes en espiración se observan escasas imágenes de atrapamiento aéreo No se identifica imágenes de condensación ni nódulos mayores de 4 mm. Superficies pleurales y pericardio sin alteraciones. Corazón de tamaño normal. Grandes vasos mediastínicos de trayecto normal. La arteria pulmonar mide 33 mm. Ateromatosis aórtica parcialmente calcificada. Placa calcificada en la arteria subclavia derecha. Linfonodos mediastínicos de tamaño normal. Esqueleto torácico sin lesiones destructivas. Cambios degenerativos en columna dorsal.
IMPRESIÓN: Enfermedad pulmonar intersticial difusa, con elementos de fibrosis, con patrón de posible neumonía intersticial usual (UIP). Aumento de calibre de la arteria pulmonar. Ateromatosis aórtica y coronaria